Tomografía computada de tórax

Hallazgos:
Examen técnicamente adecuado, con buena opacificación de la arteria pulmonar y sus ramas. No se observan defectos de llene en el árbol arterial pulmonar compatibles con trombos. Tronco de la arteria pulmonar de 22 mm de diámetro, normal. Cámaras cardiacas de tamaño conservado, con relación VD/VI < 1. Restantes vasos mediastínicos, sin alteraciones. No se observa adenopatías mediastínicas. Engrosamiento pleural basal posteromedial derecho, en el 10° espacio intercostal, de 8 x 33 mm en el eje axial, sin cambios. No se observa derrame pleural ni pericárdico. Árbol traqueo-bronquial principal permeable. Leve enfisema paraseptal en el LID, en relación a focos de exostosis vertebral, sin cambios. No se observa imágenes de condensación ni nódulos sospechosos. Fractura antigua en el 5° arco costal derecho, sin cambios.

Impresión diagnóstica:
Examen sin evidencias de tromboembolismo pulmonar. Engrosamiento focal pleural basal derecho, sin cambios. Resto sin variaciones.